Tomografía computada de tórax
Hallazgos: Tráquea y bronquio fuentes permeables. Grandes vasos mediastínicos de calibre y trayecto conservado. Placas de calcio en la pared aórtica. En parénquima pulmonar destacan opacidades reticulares de predominio subpleural asociado a algunas bronquiolectasias en lóbulo superior izquierdo, aumento de densidad en vidrio esmerilado en las zonas de fibrosis y otras sin evidente fibrosis. Respeto de los senos costofrénicos. Leve patrón de atenuación en mosaico con focos de atropamiento aéreo. No observo derrame pleural ni neumotórax. Linfonodos mediastínicos de tamaño conservado. Silueta cardiaca de tamaño normal. Calcificaciones parietales en arco aórtico y aorto descendente. No observo compromiso enfisematoso.
Impresión: Signos de enfermedad pulmonar intersticial sin características de UIP. En el diagnóstico cabe mencionar una neumonitis por hipersensibilidad crónica